HALLAZGOS: Tráquea y bronquios principales permeables. No se observan imágenes de condensación ni nódulos sospechosos. Finas opacidades reticulares en la periferia de ambos lóbulos inferiores, asociando leve dilatación de bronquios distales, sin cambios significativos al comparar con estudio del 2015. No se observa elementos de panalización. Bandas atelectásicas bibasales y en língula. Vasos mediastínicos de trayecto y calibre conservados. Calcificaciones parietales aórticas y en origen de arterias subclavia izquierda y carótida común derecha. Pericardio sin alteraciones. No se observa derrame pleural. Corazón de tamaño normal. Calcificaciones en plano valvular aórtico. Extensas calcificaciones en vasos coronarios. No se identifican linfonodos mediastínicos ni hiliares mayores de 10 mm. Algunos linfonodos subcarinales e hiliares derechos calcificados. Esqueleto torácico sin lesiones destructivas ni infiltrativas evidentes.
IMPRESIÓN: Examen sin evidencias de diseminación torácica de primario conocido. Leve compromiso intersticial inespecífico en bases pulmonares, con ausencia de elementos de fibrosis y sin cambios significativos. Ateromatosis cálcica aorto coronaria y de vasos supraaórticos.